Informe de TC de tórax
Hallazgos: Tráquea y bronquios principales permeables. Respecto a exámenes previos, se advierte un compromiso pulmonar difuso que se caracteriza por aumento de la densidad en vidrio esmerilado, fina opacidad reticular, y engrosamiento de los septos interlobulillares, que se distribuye tanto en la región central como periférica de ambos campos pulmonares, no hay áreas de panalización. Al igual que en el estudio previo se advierte una imagen tubular bifurcada en el lóbulo inferior derecho, que presenta un contenido con densidad de partes blandas y pulmón adyacente de baja densidad, también permanece sin variación significativa una masa pulmonar en el segmento superior del lóbulo inferior derecho, de aproximadamente 4 cm. El parénquima adyacente a esta última imagen presenta condensación, no evidente en estudio previo. Aorta de calibre normal, calcificada a nivel del arco. Persiste hipertrofia de arteria bronquial derecha, que en estudios previos se demostró irriga preferentemente la masa descrita. La arteria pulmonar es de calibre aumentado (3.4 cm). Corazón de tamaño normal. No hay derrame pleural ni pericárdico.
Impresión diagnóstica: Broncocele y masa pulmonar del pulmón derecho, que no han variado respecto a su tamaño desde año 2008. Compromiso pulmonar difuso no evidente en estudio, y que plantea daño pulmonar por drogas. Ateromatosis cálcica aórtica. Hipertrofia de arteria bronquial derecha. Signos de hipertensión pulmonar.